TC de tórax
Hallazgos: Examen limitado por artefacto de movimiento. Árbol tráqueo-bronquial principal permeable. Se obtiene una adecuada opacificación de los grandes vasos mediastínicos, que son de trayecto y calibre normal, tronco de arteria pulmonar de calibre normal (2,5 cm), sin imágenes endoluminales sugerentes de trombosis.. Pulmones bien insuflados, se observan múltiples focos de condensación, asociado a áreas de vidrio esmerilado en forma bilateral, con mayor compromiso del lóbulo superior y medio derecho. Derrame pleural bilateral, moderado a derecha y leve a izquierda. No se observa linfonodos mediastínicos aumentados de tamaño. Corazón de tamaño normal. No se observa derrame pericárdico. Numerosas adenopatias axilares derechas.
Impresión: Extensas condensaciones bilaterales de predominio en ambos lóbulos superiores rodeados de opacidad en vidrio esmerilado. Estos hallazgos dado el antecedente clinico, pudieran estar en el contexto de una hemorragia alveolar. Derrame pleural bilateral, moderado a derecha y leve a izquierda. Numerosas adenopatias axilares derechas.